INFORME DE TC DE TÓRAX

HALLAZGOS:
Árbol traqueo bronquial principal permeable. El pequeño nódulo cavitado del LSI (imagen 43) disminuyó de tamaño y su pared se observa fina. Mide 4 mm de diámetro. Se ha hecho evidente que la otra imagen nodular cavitada corresponde a un pequeño bronquio subsegmentario de pared engrosada. No presenta cambios. El nódulo sólido con calcificación central de 6 mm de diámetro en el LSD (imagen 50), se observa de menor tamaño. Pequeñas bandas atelectásicas basales izquierdas. No se observa linfonodos mediastínicos aumentados de tamaño. Engrosamiento nodular del itsmo tiroídeo. Catéter de quimioterapia con su extremo distal en vena cava superior.

IMPRESIÓN DIAGNÓSTICA:
Pequeño nódulo pulmonares cavitado de lóbulo superior derecho, de menor tamaño que en examen previo. Nódulo con calcificación central de aspecto benigno en el lóbulo superior derecho.